TC de tórax

Antecedentes clínicos:
Tumor maligno de colon en etapificación.

Hallazgos:
Tráquea y bronquios de calibre normal, permeables. No se identifican áreas de condensación ni nódulos pulmonares de carácter sospechoso. No hay evidencias de derrame pleural. Corazón de tamaño normal. Arteria pulmonar de calibre conservado. Aorta de calibre normal, con placas de ateroma parcialmente calcificadas en las paredes. No se identifica adenopatías en mediastino. Glándula tiroides polilobulada con nódulos hipodenso de 7 mm y extensión intratorácica retrovascular. No se identifican lesiones óseas destructivas. Foco esclerótico en cuerpo vertebral de T1, de carácter inespecífico.

Impresión:
Sin evidencias de diseminación secundaria. Ateromatosis aórtica. Bocio nodular, con extensión intratorácica.